TC de tórax

Descripción de hallazgos:
Tráquea y bronquios permeables, de calibre conservado. Enfisema pulmonar centro-lobulillar y algunos quistes enfisematosos bilaterales. Opacidades en vidrio esmerilado de distribución centro-lobulillar, preferente en los lóbulos superiores y parcheados en los lóbulos inferiores con aspecto de una enfermedad bronquiolar e intersticial asociada al tabaco. Superficies pleurales normales. Grandes vasos de trayecto y calibre conservado. Placas de ateroma en la pared aórtica. Corazón de tamaño normal. Pericardio sin alteraciones. La opacidad proyectada en el lóbulo medio en la radiografía corresponde a una hernia de Morgagni con contenido adiposo en su interior.

Impresión diagnóstica:
Enfisema pulmonar. Signos de enfermedad bronquiolar e intersticial asociada al tabaco (bronquiolitis respiratoria y neumonía intersticial escamativa). Hernia de Morgagni. Ateroesclerosis aórtica.